TC DE TÓRAX

DESCRIPCIÓN DE HALLAZGOS:
Tráquea y bronquios principales permeables. Parénquima pulmonar insuflado, opacidades centrolobulillares tenues de predominio en lóbulos superiores sugerentes de bronquiolitis. Pequeñas imágenes de impactación mucosa bronquial. Superficies pleurales, pericardio sin alteraciones. Corazón y grandes vasos mediastino de calibre y trayecto normales, no se demostró adenopatías mediastínicas ni axilares. En la estructura ósea del tórax no observo lesiones destructivas.

IMPRESIÓN DIAGNÓSTICA:
No se demostró diseminación torácica. Signos de bronquiolitis celular.